Tomografía computada de tórax
Descripción de hallazgos: Examen técnicamente adecuado, con buena opacificación de la arteria pulmonar y sus ramas. No se observan defectos de llene en el árbol arterial pulmonar compatibles con trombos. Tronco de la arteria pulmonar de 26 mm de diámetro. Cámaras cardiacas de tamaño conservado, con relación VD/VI < 1. Calcificaciones coronarias. Mínimo derrame pericárdico. Aorta de calibre normal, permeable. Ateromatosis cálcica aórtica y de vasos supra aórticos. No se observan linfonodos mediastínicos aumentados de tamaño. Superficie pleural sin alteraciones. Árbol traqueo-bronquial principal permeable. No se observan imágenes de condensación ni nódulos sospechosos. Atelectasias subsgmentarias basales izquierdas y del segmento basal posterior y lateral del lóbulo inferior derecho.
Impresión diagnóstica: Examen sin evidencias de tromboembolismo pulmonar. Ateromatosis cálcica aorto-coronaria y de vasos supra aórticos. Mínimo derrame pericárdico.